Hallazgos: Vía aérea principal permeable. Tubo traqueal con extremo a 20 mm de la carina. Extensos focos de condensación que comprometen la totalidad de los lóbulos inferiores, la língula, parte del lóbulo superior izquierdo y lóbulo medio y opacidades de relleno alveolar de distribución en parche en el lóbulo superior derecho, de mayor tamaño que en examen previo. Sólo se observa disminución de tamaño de un foco peribroncovascular del segmento medial del lóbulo medio. Derrame pleural moderado bilateral, de similar cuantía que en examen previo, de baja densidad. No se observa neumotórax. Grandes vasos mediastínicos de trayecto conservados. Cámaras cardíacas de tamaño conservado. Calcificaciones en arterias coronarias. Linfonodos cervicales inferiores y mediastínicos menores de 10 mm. Catéteres centrales derechos con extremos en vena cava superior. Sonda enteral con extremo infradiafragmático. Marcado aumento de la densidad del tejido adiposo subcutáneo de la pared toraco abdominal. Signos de daño hepático crónico asociado a moderada cantidad de líquido libre peritoneal en los segmentos visibles del abdomen. Colelitiasis. Quistes renales derechos.
Impresión: Hallazgos compatibles con neumonia multifocal, con progresión respecto a examen previo. Derrame pleural moderado bilateral. Signos de edema del tejido adiposo subcutáneo en la pared toraco abdominal. Signos de daño hepático crónico asociado a ascitis moderada. Colelitiasis. Ateromatosis de arterias coronarias.